TOMOGRAFÍA COMPUTADA DE TÓRAX

HALLAZGOS:
Árbol traqueo-bronquial principal permeable. Pulmones adecuadamente insuflados, sin imágenes de condensación ni nódulos mayores de 3 mm. Superficies pleurales y pericardio sin alteraciones. Grandes vasos mediastínicos sin alteraciones. La arteria pulmonar mide 23 mm, la aorta ascendente 32 mm y la descendente 24 mm. Linfonodo paratraqueal derecho levemente aumentado de tamaño, mide 11 mm de diámetro menor. No se observa derrame pleural. Corazón de tamaño normal. Esqueleto torácico sin lesiones.

IMPRESIÓN DIAGNÓSTICA:
Examen sin hallazgos significativos.